TC DE TÓRAX

HALLAZGOS:
Aorta torácica permeable y de calibre conservado, sin imágenes parietales hiperdensas ni flap de disección. Origen de los troncos supraaórticos, tronco celíaco, arteria mesentérica superior y arterias renales permeables. Tronco de la arteria pulmonar de calibre normal. Corazón de tamaño normal. Calcificaciones en arterias coronarias. Mínima cantidad de líquido pericárdico. Linfonodos mediastínicos de tamaño normal. Vía aérea principal permeable. Fenómenos atelectásicos en lóbulos inferiores y língula. Nódulos pulmonares de 4 mm en segmento superior y 5 mm en segmento basal lateral del lóbulo inferior derecho. No se observa derrame pleural. Masa sólida retroperitoneal lateralizada a izquierda, que desplaza y engloba las estructuras vasculares adyacentes, sin invadirlas y se acompaña de algunos linfonodos regionales aumentados de tamaño hasta 18 mm. Pequeñas imágenes focales hipodensas en segmento hepático II de aspecto quístico, la mayor de 8 mm.

IMPRESIÓN DIAGNÓSTICA:
Nódulos pulmonares derechos de naturaleza indeterminada. Masa retroperitoneal izquierda que pudiera corresponder a proceso linfoproliferativo. Quistes hepáticos izquierdos. Ateromatosis coronaria.